Hallazgos:
Árbol tráqueo-bronquial principal permeable. Intubación monobronquial derecha. Grandes vasos mediastínicos de calibre normal. Aorta elongada Atelectasia bibasales. Resto de pulmones bien insuflados, sin imágenes de condensación ni nódulos. No se observa derrame pleural. No se observa linfonodos mediastínicos aumentados de tamaño. Corazón de tamaño normal.

Impresión:
Tubo endotraquel en bronquio derecho. Atelectasias bibasales. Atelectasias bibasales.